Informe de TC de tórax
Hallazgos: Adecuado contraste de la arteria pulmonar y sus ramas. No se observa defectos de llene sugerentes de trombos. Tronco arterial pulmonar de calibre normal. Corazón aumentado de tamaño, por crecimiento de las cámaras izquierdas. No se observa derrame pericárdico. Moderado derrame pleural bilateral. Aorta torácica con placas de ateroma calcificadas parietales. No se identifica adenopatías mediastínicas. Vía aérea principal permeable. No se observa focos de condensación. Engrosamiento del intersticio axial y periférico bilateral, con algunas opacidades en vidrio esmerilado peribroncovasculares en los lóbulos inferiores. Enfisema pulmonar centrolobulillar leve a moderado. Pequeño nódulo sólido de 4 mm paracisural en el lóbulo inferior derecho, inespecífico. Esqueleto torácico sin lesiones infiltrativas o traumáticas. Gran lesión quística hepática izquierda de 11 cm.
Impresión: Sin evidencias de tromboembolismo pulmonar. Derrame pleural bilateral moderado. Hallazgos compatibles con edema pulmonar. Enfisema pulmonar leve a moderado. Ateromatosis aórtica. Cardiomegalia, a expensas de cámaras izquierdas.